TOMOGRAFÍA COMPUTADA DE TÓRAX
DESCRIPCIÓN DE HALLAZGOS: Sarcoma de Ewing. Se compara con examen del marzo de 2019. Hallazgos. Tráquea y bronquios fuentes permeables. El derrame pleural derecho actualmente es extenso, con densidad de agua, sin signos de loculación, determina atelectasia completa del lóbulo inferior y parcial de los lóbulos superior derecho y medio. No se observa condensaciones ni nódulos pulmonares, tampoco neumotórax. También han aumentado significativamente de tamaño las masas en las partes blandas de la pared torácica derecha, región axilar y segmento proximal del brazo derecho, como ejemplo, una lesión pectoral derecha que medía 33 mm actualmente mide 60 mm y otra lesión subcutánea dorsal que medía 30 mm ahora mide 54 mm, estas lesiones también presentan centro hipodenso, posiblemente necrótico. La masa de partes blandas de la región axilar envuelve los vasos, la arteria subclavia derecha es de menor tamaño que lo habitual y la vena no tiene representación en los tercios medio ni distal, salvo el segmento proximal donde se encuentra el catéter de reservorio, cuyo extremo distal está en vena cava superior. También hay menor calibre de las venas yugular interna y subclavia izquierdas, con desarrollo de circulación colateral mediastínica y de la pared torácica superior izquierda, como secuelas de trombosis. Grandes vasos del mediastino de calibre normal. Corazón de tamaño normal. No se observa derrame pericárdico. Adenopatía subcarinal de 21 mm. Pequeñas adenopatías en cadena mamaria interna derecha. Ha aparecido engrosamiento nodular en la superficie pleural izquierda de aproximadamente 10 mm de espesor. Signos de edema de la pared toracoabdominal lateral derecha. No se observa fracturas. Varias imágenes hipodensas en esternón y cuerpos vertebrales. Clips metálicos pectorales derechos.